TC DE TÓRAX
DESCRIPCIÓN DE HALLAZGOS: Vía aérea central permeable. Discreto engrosamiento parietal bronquial difuso. Escasas secreciones mucosas en la tráquea. Enfisema paraseptal leve en lóbulos superiores y trazas de enfisema centrolobulillar en lóbulo superior derecho, língula y lóbulo inferior izquierdo. Opacidades reticulares periféricas y vidrio esmerilado subpleural, predominantemente en língula, lóbulo medio y en ambos lóbulos inferiores. Se asocia a escasas bronquiectasias por tracción. No se identifica panalización ni focos de condensación. Nódulo sólido de 10 mm ubicado en el segmento basal posterior del lóbulo inferior derecho, adyacente a la cúpula diafragmática. (Imágenes 213), con aspecto de linfonodo. Otro nódulo sólido poligonal de 8 mm en língula (imagen 184) Grandes vasos mediastínicos de calibre y trayecto conservados. Ateromatosis calcificada aórtica y de vasos supraaórticos. Corazón de tamaño normal. Ateromatosis calcificada de vasos coronarios. No se reconoce derrame pericárdico. No se identifican adenopatías mediastínicas. Esqueleto sin lesiones traumáticas ni infiltrativas.
IMPRESIÓN DIAGNÓSTICA: Enfermedad pulmonar intersticial difusa, con escasos elementos de fibrosis, patrón indeterminado. Enfisema pulmonar. Nódulos pulmonares bilaterales, con aspecto sugerente de linfonodo . Ateromatosis calcificada aórtica y de vasos coronarios.